Informe de TC de tórax

Hallazgos:
Árbol traqueo-bronquial principal permeable. Pulmones adecuadamente insuflados. Numerosos y pequeños focos de condensación y opacidades en vidrio esmerilado, de distribución periférica y algunos peribroncovasculares, en ambos lóbulos inferiores y superiores. Superficies pleurales y pericardio sin alteraciones. Corazón de tamaño normal. Grandes vasos mediastínicos de trayecto y calibre normales. No se observan linfonodos mediastínicos aumentados de tamaño. Esqueleto torácico sin agresivas.

Impresión:
Hallazgos altamente sugerentes de neumonía multifocal COVID-19.